INFORME DE TC DE TÓRAX

ANTECEDENTES CLÍNICOS:
Sepsis severa foco desconocido.

HALLAZGOS:
Vía aérea principal permeable. No se observa focos de condensación. Opacidades reticulares y en vidrio esmerilado periféricas pulmonares bilaterales de predominio basal, asimétricas, mayores a derecha, con leve respeto subpleural y áreas de aspecto lobulillar, asociadas a aisladas bronquiectasias por tracción, no observándose panal. No se observa focos de condensación. Mínimo engrosamiento septal liso pulmonar bilateral, puede ser congestivo. No se identifica nódulos pulmonares ni derrame pleural. Grandes vasos mediastínicos permeables y calibre normal, con algunas placas de ateroma parietales aórticas. Reservorio subcutáneo pectoral derecho con extremo de catéter en vena cava superior. Corazón tamaño normal, no se observa derrame pericárdico. Pequeñas adenopatías axilares izquierdas, con aumento de densidad del tejido adiposo circundante, sin colecciones. Signos de edema del tejido adiposo subcutáneo de la pared torácica pectoral izquierda. Leve acuñamiento anterior de T11, con erosiones de la plataforma superior del cuerpo vertebral.

IMPRESIÓN:
Signos de enfermedad pulmonar intersticial, con patrón indeterminado para neumonía intersticial usual. Adenopatías axilares izquierdas. Leve acuñamiento vertebral dorsal bajo.